Tomografía computada de tórax

Hallazgos:
Árbol traqueo-bronquial principal permeable. No se observan imágenes de condensación ni nódulos mayores de 6 mm. Superficies pleurales y pericardio sin alteraciones. Corazón de tamaño normal. Grandes vasos mediastínicos de trayecto y calibre normales. No se observan linfonodos mediastínicos aumentados de tamaño. Pequeño resalte cortical en el aspecto superior del muro anterior de T4 sugerente de fractura compresiva, sin compromiso del muro posterior.

Impresión diagnóstica:
Pequeña fractura compresiva del aspecto superior del muro anterior de T4, sin compromiso del muro posterior.